HALLAZGOS: Árbol traqueo-bronquial principal permeable. Nódulos previamente descritos, en el segmento basal lateral del LII de 7 mm (imagen 116) y en el segmento apical del LSD (imagen 28), sin cambios. No se observan nuevos nódulos sospechosos. No se observan focos de condensación o signos de una enfermedad intersticial. Superficies pleurales y pericardio sin alteraciones. Corazón de tamaño normal. Grandes vasos mediastínicos de trayecto y calibre normales. No se observan linfonodos mediastínicos mayores de 10 mm de diametro menor. Esqueleto torácico sin lesiones traumáticas ni infiltrativas evidentes.
IMPRESIÓN: Nódulos pulmonares, estables de tamaño en los ultimos 36 meses.